Tomografía computada de tórax
Hallazgos: Árbol tráqueo-bronquial principal permeable. Grandes vasos mediastínicos de trayecto y calibre normal. Calcificaciones parietales de la aorta. Fina banda atelectasica en el lobulo inferior derecho y foco de condensación periferico en segmentos basales de este lobulo. Derrame pleural leve bilateral mayor a izquierda. No se observa linfonodos mediastínicos aumentados de tamaño. Corazón de tamaño normal. Sonda nasogástrica con extremo distal en estómago.
Impresión diagnóstica: Ateromatosis aortica. Banda atelectasica y pequeño foco de condensación periferico en el lobulo inferior derecho. Leve derrame pleural bilateral.